TC de tórax

Hallazgos:
Aorta torácica de calibre y trayecto conservado en todos sus segmentos. No se observan flap de disección ni hallazgos sugerentes de hematoma intramural o úlcera penetrante. Medidas de la aorta: Porción sinusal: 30 mm. Unión sinotubular: 25 mm. Aorta ascendente en su diámetro mayor: 38 mm. Arco aórtico distal: 24 mm. Aorta descendente: 24 mm. El tronco de la arteria pulmonar mide 24 mm. Corazón de tamaño normal. No se observan linfonodos mediastínicos aumentados de tamaño. Superficie pleural y pericardio sin alteraciones. Árbol tráqueo-bronquial principal permeable. Pequeño divertículo traqueal posterior. Tenue reticulado basal posterior bilateral probablemente dado por hipoinsuflación. Esqueleto torácico sin lesiones.

Impresión:
Examen sin hallazgos de significado patológico.